ANTECEDENTES CLÍNICOS:
Sepsis de foco no precisado.

DESCRIPCIÓN DE HALLAZGOS:
Tubo traqueal bien situado. No se identifican focos de condensación. Enfisema pulmonar visible en las regiones apicales. Derrame pleural bilateral leve, mayor a izquierda. El derrame a derecha presenta componente leve en la cisura mayor. Atelectasia en los lóbulos inferiores en relación al derrame. Aorta torácica y arteria pulmonar de calibre conservado. Placas de calcio en la pared aórtica y en arterias coronarias. Catéter venoso en vena cava superior. Corazón aumentado de tamaño. Calcificaciones en la pared anterior y septal compatible con secuelas de infarto previo. Cambios post cirugía de revascularización miocárdica. Algunos linfonodos mediastínicos levemente aumentados de tamaño, de hasta 12 mm Sonda enteral avanzada a la cavidad gástrica. Estructura ósea sin lesiones destructivas o infiltrativas. Suturas metálicas esternales. Líquido libre intraabdominal de ubicación predominante perihepática. Vesícula moderadamente distendida y con imagen cálcica parcialmente visible.

IMPRESIÓN:
Leve derrame pleural bilateral mayor a izquierda. Cardiomegalia y secuelas de infarto previo. Enfisema pulmonar. Aterosclerosis aórtica y coronaria. Líquido libre intraabdominal. Se sugiere evaluación dirigida abdominal.